Tomografía computada de tórax
Hallazgos: Vía aérea principal permeable. Algunas bronquiectasias bilaterales, sin cambios. No se observa foco de condensación. Persiste opacidad focal de 10 mm en vidrio esmerilado en la periferia del segmento ápico - posterior del lóbulo superior izquierdo. Nódulo de 5 mm en segmento basal antero- medial del lóbulo inferior izquierdo, sin cambios. El nódulo de 5 mm en el segmento basal posterior ya no es visualizado. No se observa derrame pleural. Grandes vasos mediastínicos sin cambios. Calcificaciones parietales aórticas. Corazón de tamaño normal. Linfonodos mediastínicos de tamaño normal. Tiroides difusamente aumentada de tamaño.
Impresión: Opacidad nodular en vidrio esmerilado persistente en el lóbulo superior izquierdo. Pequeño nódulo en el lóbulo inferior izquierdo de naturaleza indeterminada. Bronquiectasias bilaterales sin cambios. Bocio difuso. Ateromatosis aórtica.